DESCRIPCIÓN DE HALLAZGOS: Adecuado contraste de la arteria pulmonar y sus ramas principales. No se observa defectos de llene sugerentes de trombos en el árbol arterial pulmonar. Tronco de la arteria pulmonar de calibre normal. Corazón de tamaño conservado, sin derrame pericárdico. No se observa trombos intracavitarios. Aorta torácica de calibre normal, permeable. No se observa adenopatías mediastínicas. No se observa derrame pleural. Vía aérea principal permeable. Engrosamiento de las paredes bronquiales leve. No se observa focos de condensación ni nódulos sospechosos. Atelectasias en banda en el lóbulo medio. Severa incurvación escoliótica de columna dorsolumbar de convexidad derecha.
IMPRESIÓN: Sin evidencias de tromboembolismo pulmonar.